HALLAZGOS:
Examen técnicamente adecuado, con buena opacificación de la arteria pulmonar y sus ramas. No se observa defectos de llene en el árbol arterial pulmonar compatible con trombos. El tronco de la arteria pulmonar mide 33 mm de diámetro. Corazón aumentado de tamaño con relación VD/VI menor a 1. Calcificaciones en arterias coronarias. Pericardio sin alteraciones. Calcificación del anillo mitral. Aorta de calibre y trayecto habituales, con calcificaciones parietales. Troncos supraaórticos de calibre conservado y permeables, con calcificaciones parietales. No se identifica linfonodos mediastínicos aumentados de tamaño. No se observa derrame pleural. Tubo endotraqueal a 22 mm de la carina. Pulmones hipoinsuflados. Árbol tráqueo bronquial principal permeable. No se observa focos de condensación. Atelectasias de los segmentos basales posteriores de los lóbulos inferiores. No se identifica nódulos sospechosos. Esqueleto torácico sin lesiones infiltrativas. Subluxación anterior glenohumeral izquierda, con fractura levemente desplazada de la glenoides anterior y algunas calcificaciones en las partes blandas perihumerales izquierdas. Sonda enteral avanzada a abdomen. Catéter yugular derecho con extremo distal en vena cava superior. Contenido lineal hiperdenso en el lumen vesicular.

IMPRESIÓN:
Examen sin evidencias de tromboembolismo pulmonar. Dilatación de la arteria pulmonar, que puede traducir hipertensión pulmonar. Atelectasias bibasales. Ateromatosis aórtica, de vasos supraaórticos y coronaria. Contenido hiperdenso vesicular, puede corresponder a barro biliar. Subluxación anterior glenohumeral izquierda, con fractura de la glenoides anterior, compatible con lesión de Bankart